TC de tórax

Hallazgos:
En el segmento apicoposterior del lóbulo superior izquierdo se visualizan bronquiectasias quísticas y disminución de volumen. Granulomas calcificados en el lóbulo superior izquierdo el mayor de ellos de 1 cm. Bronquiectasia en el segmento superior del LII y pequeño granuloma calcificado. Enfisema paraseptal y centrolobulillar de predominio en los lóbulos superiores moderado Se visualizan imágenes engrosamiento bronquial y opacidades nodulares con morfología de árbol en brote en el segmento anterior del lóbulo superior derecho, segmento lingular y menos destacado en lóbulos inferiores. Foco de consolidación periférica en el lóbulo medio. Superficies pleurales normales. Aorta toráxica, tronco de arteria pulmonar y vasos supraaórticos de calibre normal. Calcificaciones parietales aortica. Corazón de tamaño normal. Pericardio normal. Linfonodos mediastínicos prominentes , el de la ventana aortopulmonar parcialmente calcificado.

Impresión diagnóstica:
1.- Secuelas de TBC. Bronquiectasias en el lóbulo superior izquierdo y atelectasia parcial. Granulomas calcificados. 2.- Enfisema paraseptal y centrolobulillar moderado. 3.- Hallazgos de infección de la vía aérea distal por germen habitual o reactivación TBC. 4.- Ateromatosis cálcica aórtica.